TC de tórax

Hallazgos:
Árbol traqueo-bronquial principal permeable. Engrosamiento de paredes bronquiales y secreciones. Enfisema paraseptal substancial y centrolobulillar moderado, bilateral, de predominio en ambos lóbulos superiores. Nódulos pulmonares calcificados en el segmento posterior del lóbulo superior derecho, ambos miden aproximadamente 4 mm (imagen 66 y 78). No se observan imágenes de condensación. Superficies pleurales y pericardio sin alteraciones. Corazón de tamaño normal. Grandes vasos mediastínicos de trayecto y calibre normales. Extensa ateromatosis cálcica de las arterias coronarias, aorta y de vasos supraaórticos. No se observan linfonodos mediastínicos aumentados de tamaño. No se identifican lesiones óseas traumáticas ni infiltrativas a esqueleto torácico.

Impresión diagnóstica:
Enfisema pulmonar moderado. Extensa ateromatosis aórtica, de vasos supraaórticos y de las arterias coronarias.